TOMOGRAFÍA COMPUTADA DE TÓRAX
HALLAZGOS: Pulmones hipoinsuflados. Árbol tráqueo-bronquial principal permeable. No se observa focos de condensación ni nódulos mayores de 5 mm. Atelectasias segmentarias basales. Leve enfisema de predominio centrolobulillar. Derrame pleural bilateral, mayor a izquierda, leve, sin signos de tabicación. Calcificaciones pleurales derechas. Corazón de tamaño normal. Grandes vasos mediastínicos de trayecto y calibre normal. Extensa ateromatosis en arco aórtico, vasos supraaórticos y aorta descendente. Lesiones hipodensas tiroideas izquierdas de 3 mm. No se observa linfonodos mediastínicos aumentados de tamaño. Acuñamiento anterior del cuerpo vertebral T12. Catéter subclavio izquierdo con extremo distal en vena braquiocefálica derecha. Leve dilatación de la vía biliar intrahepática, la extrahepática esde calibre normal.
IMPRESIÓN DIAGNÓSTICA: Leve enfisema pulmonar. Derrame pleural bilateral, mayor a izquierda. Ateromatosis extensa aórtica y de vasos supraaórticos. Fractura por acuñamiento de cuerpo vertebral T12. Pequeños nódulos tiroideos.